Tomografía computada de tórax
Hallazgos: Vía aérea principal permeable. No se observan focos de condensación ni nódulos sospechosos. No se identifica derrame pleural ni pericárdico. Corazón de tamaño normal. Grandes vasos mediastínicos permeables. El tronco de la arteria pulmonar mide 29 mm. Como variante anatómica se identifica una arteria subclavia derecha aberrante originada directamente de un segmento focalmente dilatado del arco aórtico, con un trayecto retroesofágico. No se identifican linfonodos mayores de 10 mm. No se observan lesiones óseas de aspecto agresivo.
Impresión: Sin hallazgos significativos.